TC DE TÓRAX
DESCRIPCIÓN DE HALLAZGOS: Árbol traqueobronquial principal permeable. No se identifican imágenes de condensación. La lesión nodular mal definida, de bordes algo espiculados en el segmento superior del lóbulo inferior izquierdo (imagen 71), que determina retracción de la cisura mayor izquierda y mide 16 mm en su eje axial mayor, no muestra cambios significativos de tamaño respecto a estudio de mayo de 2018. Disminución de volumen del lóbulo superior izquierdo con cambios parenquimatosos de aspecto cicatricial en región apical, sin cambios respecto a estudio previo. Pequeño opacidad subpleural en vidrio esmerilado en el segmento posterior de lóbulo superior derecho, sin cambios. No han aparecido nuevos nódulos sospechosos. No se observa derrame pleural. Mínima cantidad líquido pericárdico. Pequeña hernia de Bochdalek bilateral, a derecha con leve protrusión del tejido adiposo, sin signos de complicación. Se asocia la presencia de una banda atelectásica adyacente en el segmento basal posterior derecho y discretas bronquiectasias por tracción. Corazón de tamaño normal. Grandes vasos mediastínicos de calibre normales. Placas de ateroma calcificadas en el arco aórtico. Arterias carótidas comunes de trayecto elongado. No se observan adenopatías mediastínicas, hiliares ni axilares. Cambios postquirúrgicos de mastectomía total izquierda. Ya no se visualiza la lesión mamaria izquierda descrita en estudio previo. Aumento del grosor de la musculatura pectoral y del plano cutáneo adyacentes, asociado a mayor atenuación del celular subcutáneo local. No se lentifica lesiones óseas traumáticas ni infiltrativas evidentes en el esqueleto torácico. Cambios degenerativos multisegmentarios de la columna dorsal.
IMPRESIÓN: Lesión nodular del segmento superior del lóbulo inferior izquierdo de naturaleza indeterminada, estable. Mastectomía total izquierda con aumento el grosor de la musculatura pectoral y del plano cutáneo adyacentes, hallazgos que si bien pueden estar en contexto postquirúrgico reciente, se sugiere controlar. Ateromatosis aórtica. .